Descripción de hallazgos:
Árbol tráqueo-bronquial principal permeable, tubo traqueal bien posicionado. Respecto de examen previo, se ha drenado la mayor parte del neumotórax izquierdo mediante un tubo pleural que tiene su extremo distal dirigido hacia el reborde mediastínico superior izquierdo, persiste neumotórax laminar. No hay desplazamiento de las estructuras vasculares mediastínicas. El campo pulmonar izquierdo se observa mejor expandido y con menor artefacto de movimiento que en el estudio precedente, condensación de gran parte del campo pulmonar izquierdo, con respeto de una pequeña zona periférica en lóbulo superior, presenta múltiples cavitaciones anfractuosas que predominan en el lóbulo superior. El escaso parénquima no condensado del campo izquierdo muestra un par de bulas subpleurales, la de mayor tamaño mide 2,5 cm ubicada en el ápice. En el campo pulmonar derecho se observa múltiples opacidades con morfología en árbol en brote, pequeños nódulos cavitados centro-lobulillares en el lobulo superior, y un área periférica de relleno alveolar en el lóbulo inferior. Hay algunas bulas de hasta 1 cm a derecha. No observo derrame pleural. La arteria pulmonar se advierte aumentada de calibre a nivel del tronco hasta 3,1 cm, observando adecuada permeabilidad de las ramas. Leve enfisema de las partes blandas del hemitórax izquierdo. Aorta de calibre normal. Corazón de tamaño normal. No observo derrame pericárdico. Vía venosa central con extremo distal en vena cava superior. Sonda enteral por esófago torácico con extremo distal dirigido hacia el abdomen.

Impresión diagnóstica:
Extensa neumonia cavitada en el campo pulmonar izquierdo, asociado a opacidades en árbol en brote y pequeños nódulos cavitados, plantea etiología TBC. Signos de hipertensión pulmonar. Control satisfactorio de neumotórax izquierdo drenado. Escasas bulas bilaterales, algunas subpleurales en lóbulo superior izquierdo.